Tomografía computada de tórax

Hallazgos:
Vía aérea principal permeable. No se observa focos de condensación. Bandas atelectásicas en los lóbulos inferiores. No se observa nódulos pulmonares sospechosos. No se observa derrame pleural. Grandes vasos mediastínicos de calibre conservado. Algunas calcificaciones parietales aórticas, predominantemente en aorta descendente y puntiformes a nivel de la raíz. Corazón de tamaño normal. Calcificaciones en arterias coronarias. Linfonodos mediastínicos e hiliares de tamaño normal.

Impresión:
Ateromatosis cálcica aórtica y de arterias coronarias, con mayor compromiso de aorta descendente.